Informe de TC de tórax
Descripción de hallazgos: Traquea con morfología en vaina de sable, como se observa en casos de enfermedad pulmonar obstructiva crónica. Engrosamiento bronquial bilateral. Leves cambios cicatriciales en el lóbulo superior derecho. No se observan focos de condensación ni nódulos sospechosos. No se observa derrame pleural. Grandes vasos del mediastino de trayecto y calibre conservado. Corazón de tamaño normal. No se observan adenopatías hiliares o mediastínicas. Linfonodo de la cadena mamaria izquierda, levemente aumentada de tamaño. Ateroesclerosis aórtica y coronaria. No se observan lesiones óseas de aspecto agresivo.
Impresión diagnóstica: Linfonodo aislado de la cadena mamaria izquierda aumentado de tamaño, aparentemente reactivo. Signos inflamatorios bronquiales y sugerentes de una enfermedad pulmonar obstructiva.